TC de tórax
Hallazgos: Traquea y bronquios principales permeables, de calibre normal. Signos de enfermedad pulmonar difusa, caracterizada por reticulaciones intra e interlobulillares, periféricas, con un leve predominio en lóbulos inferiores, donde se observan algunas bronquielectasias por tracción., correspondiente a signos de fibrosis. No se observa panal. Numerosos pequeños nódulos centrolobulillares, predominantemente en lóbulos superiores. Se observan nódulos en ambas cisuras mayores, de hasta 7 mm a derecha, sugerente de linfonodos. No se observan adenopatías mediastínicas, hiliares ni parietales. Grandes vasos mediastínicos de calibre y trayecto normales, permeables. No se observa derrame pleural ni neumotórax. Corazón de tamaño normal. No se observa derrame pericárdico.
Impresión: Enfermedad pulmonar difusa con elementos de fibrosis y posible patrón UIP. Pequeños nódulos centrolobulillares que pueden estar en contexto de bronquiolitis folicular asociada a AR. Nódulos pulmonares, sugerentes de linfonodos cisurales.